Informe de TC de tórax

Hallazgos:
Árbol traqueo-bronquial principal permeable. Se identifican múltiples focos de condensación y algunos focos de vidrio esmerilado, con engrosamiento septal liso con apariencia en empedrado, que comprometen todos los lóbulos pulmonares, de predominio en lóbulos inferiores. Superficies pleurales y pericardio sin alteraciones. Corazón de tamaño normal. Grandes vasos mediastínicos de trayecto calibre normal. No se observan linfonodos mayores de 10 mm. Esqueleto torácico sin lesiones de aspecto agresivo.

Impresión:
Neumonía multifocal, con patrón sugerente de COVID-19.